TC de tórax

Descripción de hallazgos:
Árbol tráqueo-bronquial principal permeable. Grandes vasos mediastínicos de trayecto y calibre normal. Placas ateromatosas calcificadas en arco aortico y aorta descendente torácica. Calcificaciones en arterias coronarias. Pulmones bien insuflados, sin sombras de condensación. Áreas de reticulo intralobulillar, bronquiectasias y bronquiolectasias por tracción, panalización de predominio subpleural y basal, sin cambios significativos respecto a examen previo. Nodulo de 5mm en la língula, sin cambios respecto a examen previo. Nodulo de 3mm en el segmento apical del lóbulo superior derecho, sin cambios. Nodulo de 3mm en el segmento lateral del lóbulo medio. Nodulo calcificado de 4mm en el segmento lateral basal del lóbulo inferior derecho, presente en examen previo. No se observa derrame pleural. Linfonodos mediastínicos aumentados de tamaño, sin cambios respecto a examen previo. Linfonodo paracardiaco sin cambios. Corazón de tamaño normal.

Impresión:
Enfermedad pulmonar intersticial difusa tipo UIP, sin cambios significativos respecto a examen previo. Linfonodos mediastínicos aumentados de tamaño, sin cambios. Nodulo calcificado de aspecto benigno y nodulo lingular y apical derecho, de aspecto indeterminado, sin cambios. Nodulo en lóbulo medio de aspecto indeterminado. Ateromatosis calcica aortica y coronaria.